Informe de TC de tórax
Hallazgos: Se logra adecuada opacificación de la arteria pulmonar y de sus ramas principales, no identificando defectos en el árbol arterial pulmonar sugerentes de trombo embolismo pulmonar. Corazón de tamaño normal, sin signos de sobrecarga ventricular derecha. Tronco de la arteria pulmonar de calibre normal, mide 21 mm. Cambios postquirúrgicos de reemplazo valvular aórtico con prótesis biológica. Calcificaciones en vasos coronarios y en el plano del anillo mitral. Aorta torácica de calibre normal, con leve ateromatosis calcificada. Troncos vasculares supraaórticos de origen convencional, con algunas placas ateromatosas. Vía aérea central permeable. Pequeñas dilataciones bronquiales cilíndricas en el segmento superior de lóbulo inferior izquierdo. No identifico focos de condensación ni nódulos pulmonares sospechosos. Finas bandas atelectásicas en ambas bases. Pericardio fino, sin derrame. No se observa derrame pleural. No identifico adenopatías mediastínicas. Esqueleto torácico sin lesiones agresivas. Pequeña hernia hiatal por deslizamiento. Glándula tiroides aumentada de tamaño, con nódulos de hasta 15 mm izquierda. Marcapasos en región pectoral izquierda, con extremos distales de los electrodos en aurícula derecha y VD.
Impresión: Estudio negativo para tromboembolismo pulmonar. Cambios postquirúrgicos de reemplazo valvular aórtico. Bronquiectasias en lóbulol inferior izquierdo. Ateromatosis aortocoronaria y de vasos supraaórticos. Pequeña hernia hiatal. Bocio nodular.